Tomografía computada de tórax
Hallazgos: Examen limitado por artefacto de movimiento y leve espiración. Árbol tráqueo- bronquial principal permeable. Escasas áreas de atenuación en vidrio esmerilado de distribución parcheada asociado a engrosamiento septal de predominio en zonas de declive. No se observan nódulos sospechosos ni áreas de condensación. Bandas atelectásicas subsegmentarias en ambas bases. No se observa derrame pleural. Mínima cantidad de líquido pericárdico. Tronco de la arteria pulmonar aumentado de calibre, mide 30 mm. Aorta de calibre y trayecto normales. No se observan linfonodos mediastínicos aumentados de tamaño. Esqueleto torácico sin lesiones traumáticas ni destructivas evidentes.
Impresión: Algunos signos de edema pulmonar. Aumento de calibre del tronco de la arteria pulmonar.